TC DE TÓRAX
HALLAZGOS: Adecuado contraste de arteria pulmonar y ramas segmentarias. No se observan defectos de llene sugerentes de trombos. Arteria pulmonar de calibre normal, mide 23 mm en el tronco. Cámaras cardiacas de tamaño normal, sin desviación de septo y con relación VD/VI menor a 1. Árbol tráqueo-bronquial principal permeable. Grandes vasos mediastínicos de trayecto y calibre normales. Pulmones bien insuflados, sin imágenes de condensación. Aumento de grosor del intersticio axial y periférico. Leve derrame pleural bilateral, algo mayor a derecha, asociado a opacidades bibasales de aspecto atelectásico. No se observa linfonodos mediastínicos aumentados de tamaño. Nódulo tiroideo izquierdo de 12 mm. Vía venosa yugular derecha con extremo en vena cava superior.
IMPRESIÓN DIAGNÓSTICA: Examen sin evidencias de tromboembolismo pulmonar. Signos de edema pulmonar intersticial. Leve derrame pleural bilateral. Nódulo tiroideo izquierdo.